Tomografía computada de tórax
Hallazgos: Enfisema pulmonar. Persiste el engrosamiento septal difuso bilateral y aumento de atenuación del parénquima, en algunos sectores de morfología nodular, de menor cuantía que en el estudio previo. Derrame pleural bilateral leve. Corazón de tamaño normal, con leve prominencia auricular izquierda. Adenopatías mediastínicas, hiliares son de leve mayor tamaño. Las adenopatías axilares son de mayor tamaño que en examen previo y se han hecho evidentes adenopatías supraclaviculares. Grandes vasos sin cambios. No observo lesiones óseas de aspecto agresivo. Tiroides aumentada de volumen.
Impresión: Adenopatías mediastínicas, hiliares y axilares de mayor tamaño que en estudio previo. Adenopatías supraclaviculares. Engrosamiento septal difuso de leve menor cuantía que en estudio anterior, que plantea el diagnóstico diferencial entre un edema pulmonar y compromiso intersticial secundario a enfermedad linfoproliferativa. Se sugiere considerara evaluar la función miocárdica. Derrame pleural bilateral. Enfisema pulmonar.